Descripción de hallazgos:
Vía aérea principal permeable. No se observa focos de condensación. Patrón reticular pulmonar bilateral periférico, mayor en los lóbulos inferiores, que determina extensas bronquiectasias y bronquiolectasias por tracción en língula, lóbulo medio y lóbulos inferiores, asociados a panalización y tenue vidiro esmerilado. Calcificaciones en el lumen algunas bronquiectasias del lóbulo medio. Nódulo sólido de 5 mm en el segmento posterior del lóbulo superior derecho (imagen 122). No se observa derrame pleural. Grandes vasos mediastínicos de calibre conservado. Calcificaciones parietales aórticas. Corazón de tamaño normal. Mínima cantidad de líquido pericárdico. Calcificaciones en arterias coronarias. No se observa adenopatías mediastínicas. Hemidiafragma derecho ascendido. Esqueleto torácico sin lesiones infiltrativas. Pequeñas calcificaciones hepáticas de aspecto granulomatoso. Nódulo parcialmente calcificado en la mama derecha.

Impresión:
Enfermedad pulmonar intersticial con fibrosis, con patrón compatible con UIP. Ateromatosis aortocoronaria.